Tomografía computada de tórax
Antecedentes clínicos de estudio PPD+ Hallazgos. Tráquea y bronquios de calibre normal, permeables. No se identifican lesiones nodulares pulmonares ni áreas de condensación. No se observa derrame pleural. Corazón de tamaño normal. Arteria pulmonar de calibre conservado. Aorta calibre y trayecto normales. Tronco vasculares supraaórticos de calibres normales. No se identifican adenopatías en mediastino. No se observan lesiones óseas. Leves cambios degenerativos de la columna dorsal Cálculos de hasta 9 mm en la vesícula biliar.
Impresión: Colelitiasis. Resto del examen sin hallazgos de significado patológico.